Tomografía computada de tórax
Hallazgos: Tráquea y bronquios principales permeables. No se identifican focos de condensación ni nódulos pulmonares sospechosos. Bandas atelectásicas basales. Grandes vasos mediastínicos de calibre y trayecto conservado. Ateromatosis cálcica del cayado aórtico y del segmento proximal de la arteria subclavia izquierda. Corazón de tamaño normal. No se identifica derrame pericárdico. Ateromatosis coronaria. Esófago de calibre conservado. Algunas dilataciones varicosas en su segmento distal y en la unión esófago gástrica. Tiroides de tamaño normal, con pequeño nódulo en el lóbulo derecho. No se observa adenopatías hiliares, mediastínicas ni axilares. Esqueleto óseo evaluado sin lesiones traumáticas evidentes.
Impresión: Sin evidencia de foco pulmonar. Ateromatosis aorto - coronaria. Varices esófago - gástricas.